INFORME DE TC DE TÓRAX

DESCRIPCIÓN DE HALLAZGOS:
Árbol tráqueo-bronquial principal permeable. Bronquiectasias y bandas parenquimatosas densas apicales izquierdas, de aspecto secuelar post actínico. No se observa focos de condensación. No se observa nódulos pulmonares mayores a 4 mm. No se identifica derrame pleural. Pericardio sin alteraciones. Grandes vasos mediastínicos de trayecto y calibre conservado. No se observa linfonodos mayores a 10 mm en mediastino. Fracturas costales del 3ª a la 6to arcos costales anteriores a izquierda, en distintos estadios de evolución. Clips quirúrgicos sobreproyectados en la región medial de la mama izquierda. Engrosamiento de plano cutáneo de la mama izquierda, de aspecto post tratamiento. Pequeño nódulo hipodenso tiroideo derecho.

IMPRESIÓN:
Examen sin evidencias de diseminación intratorácica de primario conocido. Fracturas costales izquierdas.